Informe de TC de tórax
Descripción de hallazgos: Árbol traqueo-bronquial principal permeable. Pulmones adecuadamente insuflados, no se observa imágenes de condensación. No se observa nódulos sospechosos. Engrosamiento pleural superior bilateral asociado a opacidades de ocupación del espacio aéreo periféricos y dilatación bronquial, que alcanzan hasta la altura del arco aórtico, mayor en las regiones apicales, con leve retracción. No se observa panalización o micronódulos. Superficies pleurales y pericardio sin alteraciones. Corazón de tamaño normal. Grandes vasos mediastínicos de trayecto y calibre normales. No se observan linfonodos mediastínicos aumentados de tamaño. Esófago distendido con líquido en su interior. Esqueleto torácico sin lesiones.
Impresión: Engrosamiento pleuroparenquimatoso apical bilateral, que pueden corresponder a cambios fibrosos residuales o estar en contexto de una fibroelastosis pleuropulmonar.